TC de tórax

Hallazgos:
Arteria pulmonar y sus ramas lobares y segmentarias permeables, de calibre y trayecto conservados, sin imágenes intraluminales sugerentes de trombos. Aorta ascendente aumentada de calibre, mide hasta 53 mm. de diámetro, con imagen de ateromatosis irregular en su pared anterior. A nivel del cayado aortico se observa una imagen lineal adyacente a la pared anterior. Todos los segmentos aorticos presentan placas de ateroma calcificados. Cavidades cardíacas de características habituales. No observo linfonodos mediastinicos aumentados de tamaño. Tráquea y bronquios principales permeables. Nódulo pulmonar, ubicado en el segmento superior del lobulo pulmonar derecho, que mide 6 mm y presenta bordes espiculados. Lesión focal hepática ubicada en el segmento VI, hipodensa, que mide 17 mm.

Impresión diagnóstica:
Exámen negativo para tromboembolismo pulmonar. Aneurisma de aorta ascendente con ateromatosis irregular en su superficie.. Nódulo pulmonar derecho de carácter inespecifico. Lesión focal hepática que pudiese corresponder a un quiste.